Informe de TC de tórax

Antecedentes:
Neoplasia de colon. Metastasectomía. Radiocirugía pulmonar.

Hallazgos:
En la región central hiliar derecha y extendiéndose en el lóbulo inferior se observa una imagen de partes blandas retráctil, que se ubica en el área de una cirugía previa (metastasectomía), con dilatación bronquial, bandas parenquimatosas a este nivel y disminución de volumen pulmonar, que impresiona corresponder a cambios secundarios a radioterapia. No se observan lesiones nodulares en este control. Persiste una banda parenquimatosa periférica de similares características a lo descrito previamente. En el resto del parénquima pulmonar no han aparecido nódulos sospechosos ni focos de condensación. Pequeñas y tenues opacidades nodulares centrolobulillares bilaterales. Superficies pleurales normales. Corazón y grandes vasos sin variaciones. Linfonodos mediastínicos e hiliares de tamaño normal. Leve aumento de tamaño de arterias bronquiales derechas. Nódulo tiroideo derecho. Estructura ósea sin lesiones destructivas o infiltrativas. Lesión de estirpe lipomatosa en la región dorsal intermuscular derecha sin cambios en los controles.

Impresión:
Cambios quirúrgicos y secundarios a neumonitis actínica en la región central hiliar y el lóbulo inferior derecho. No se observan lesiones nodulares en el presente control. Resto del estudio sin variaciones.